Informe de TC de tórax

Antecedentes clínicos de fibrosis pulmonar. Hallazgos. Tráquea y bronquios de calibre normal, permeables. Enfermedad pulmonar intersticial difusa con área fibrosis periférica , que compromete ambos lóbulos superiores e inferior. Se observa además vidrio esmerilado peribroncovascular bilateral asociado a algunas líneas septales bibasales de carácter congestivo. No se identifican áreas de condensación. Quiste pulmonar aislado de 14 mm en lóbulo inferior derecho. Leve derrame pleural bilateral mayor a derecha. Corazón globalmente aumentado de tamaño. No se observa derrame pericárdico. Catéteres de terapia de sincronización con electrodos en aurícula derecha, en VD apical y vena epicárdica ventricular izquierda. Calcificaciones en arterias coronarias. Arteria pulmonar de 26 mm. Aorta de calibre normal, con placas de ateroma calcificadas en las paredes. Pequeñas placa de ateroma calcificadas en tronco braquiocefálico. Pequeñas adenopatías paratraqueal superior derecha de hasta 12 mm. Múltiples linfonodos mediastínico de hasta 9mm. Cambio degenerativos en la columna dorsal. Lesión calcificada hepática de 13 mm.

Impresión:
Enfermedad pulmonar intersticial difusa fibrosante de patrón indeterminado. Signos congestivos pulmonares sobreagregados. Leve derrame pleural bilateral, mayor a derecha. Cardiomegalia Ateromatosis aortocoronaria y de tronco braquiocefálico.